TC de tórax

Hallazgos:
Vía aérea principal permeable, con algunas secreciones traqueobronquiales y engrosamiento difuso de las paredes bronquiales. No se identifican focos de condensación ni nódulos de carácter sospechoso.. Bandas parenquimatosas atelectásicas subsegmentarias en los lóbulos inferiores, lóbulo medio y língula. Superficies pleurales y pericardio sin alteraciones. Corazón de tamaño normal. Grandes vasos mediastínicos de trayecto y calibre normales. Placas de ateroma calcificadas en la aorta, en el origen de los vasos supraaórticos y en las arterias coronarias. No se observan linfonodos mediastínicos aumentados de tamaño. Esqueleto torácico sin lesiones traumáticas ni infiltrativas. Nódulo tiroideo hipodenso en el lóbulo izquierdo, de 13 mm.

Impresión diagnóstica:
Leve engrosamiento de las paredes bronquiales de probable origen inflamatorio-infeccioso Ateromatosis aortocoronaria. Nódulo tiroideo izquierdo.